TC DE TÓRAX
HALLAZGOS: Examen técnicamente adecuado, con buena opacificación de la arteria pulmonar y sus ramas. No se observan defectos de llene en el árbol arterial pulmonar compatibles con trombos. Tronco de la arteria pulmonar de 25 mm de diámetro. Corazón aumentado de tamaño a expensa cámaras cardíacas izquierdas, con relación VD/VI menor a 1. Mínimo derrame pericárdico. Ateromatosis aórtica, de vasos supraaórticos y coronarias. No se observan linfonodos mediastínicos mayores de 10 mm. Leve derrame pleural bilateral. Árbol traqueo-bronquial principal permeable. Engrosamiento septal liso bilateral. Tenues opacidades en vidrio esmerilado predominantemente de ubicación central, perihiliares, que puede estar en contexto de cuadro congestivo. Atelectasias pasivas bibasales. Esqueleto torácico sin lesiones óseas destructivas. Cambios degenerativos dorsolumbares.
IMPRESIÓN: Examen sin evidencias de tromboembolismo pulmonar. Signos de edema pulmonar. Cardiomegalia. Leve derrame pleural bilateral. Mínimo derrame pericárdico. Ateromatosis aórtica, de vasos supraaórticos y coronarias.